TC de tórax
Antecedentes clínicos: Tabaquismo detenido.
Hallazgos: Tráquea y bronquios permeables, de calibre conservado. Leve engrosamiento bronquial bilateral, más destacado en el segmento posterior del lóbulo superior derecho, que se asocia a opacidades en vidrio esmerilado peribronquial en este mismo segmento. No se observan focos de condensación. Vidrio esmerilado y densidades lineales irregulares posteriores bilaterales. Superficies pleurales normales, sin derrame. Grandes vasos del mediastino de trayecto y calibre normal. Placas de calcio en la pared aórtica. Corazón de tamaño normal. No se observan linfonodos mediastínicos ni hiliares aumentados de tamaño. No se observan lesiones óseas.
Impresión: Signos inflamatorios bronquiales y peribronquiales en el lóbulo superior derecho. Leve reticulado periférico posterior bilateral que puede estar en contexto de una enfermedad pulmonar intersticial inicial. Aterosclerosis aórtica.